TC de tórax
Descripción de hallazgos: Árbol tráqueo-bronquial principal permeable, como variante se ve un pequeño bronquio ciego medial al intermediario derecho, correspondiente a bronquio cardiaco. Grandes vasos mediastínicos de trayecto y calibre normal. El tronco de la arteria pulmonar mide 24 mm. La aorta ascendente mide 30 mm y la aorta descendente mide 23 mm. Algunas placas de ateroma calcificadas a nivel del arco aortico. Pulmones bien insuflados, sin imágenes de condensación. Bandas atelectásicas en el segmento apicoposterior del LSI, segmento lingular, lóbulo medio y basal subsegmentaria derecha. Quiste o bula subpleural basal medial derecha, de 29 x 10 mm. No se observa derrame pleural. No se observa linfonodos mediastínicos, hiliares ni axilares aumentados de tamaño. Corazón de tamaño normal. Acuñamiento anterior, y esclerosis de los cuerpos vertebrales T7 y L1.
Impresión: Bandas atelectásicas bilaterales, en los segmentos descritos. Fracturas flexocompresivas no recientes de T7 y L1.